HALLAZGOS:
Examen técnicamente adecuado, con buena opacificación de la arteria pulmonar y sus ramas. A nivel del nacimiento de la rama derecha de la arteria pulmonar se observa un trombo parcialmente oclusivo que se extiende hacia la rama ascendente principalmente hacia el segmento posterior, y hacia la rama interlobar comprometiendo parcialmente las ramas del lóbulo medio y ocluyendo la rama del segmento basal posterior del lóbulo inferior. El tronco de la arteria pulmonar mide 22 mm de diámetro. Las cámaras cardíacas muestran tamaño conservado, con una relación VD/VI menor a uno. Arco aórtico a derecha con arteria subclavia izquierda pasando por detrás del esófago (aberrante). Aorta ascendente mide 25 mm. Aorta descendente mide 16 mm. Opacidad en patrón de vidrio esmerilado en relación al segmento basal posterior del lóbulo inferior izquierdo que puede estar en contexto de un infarto pulmonar o hemorragia concomitante. A izquierda también se observa un pequeño foco de condensación. No se observan linfonodos mediastínicos aumentados de tamaño en superficies pleurales y pericardio sin alteraciones. Arbol tráqueo-bronquial principal permeable. Esqueleto torácico sin lesiones de carácter destructivo visible. Sobreproyectado en el tejido subcutáneo de la línea media se observa un catéter cuyo extremo distal se ubica en epigastrio. Elementos de sutura en relación al by pass gástrico. Imágenes cálcicas en ambos senos renales.

IMPRESIÓN:
Tromboembolismo pulmonar lobar y segmentario, sin signos de sobrecarga derecha. Focos de condensación y vidrio esmerilado basal que pueden corresponder a infarto o hemorragia pulmonar. Arco aórtico a derecha como variante. Nefrolitiasis bilateral.